TC de tórax

Hallazgos:
Vía aérea principal permeable. No se observan imágenes de condensación. Nódulo pulmonar de 2 mm paracisural izquierdo. Imágenes quísticas con contenido aéreo aisladas en ambos lóbulos inferiores, la mayor de 15 mm a derecha. No se observa derrame pleural ni neumotórax. Grandes vasos mediastínicos de trayecto y calibre normales. Corazón de tamaño normal. Linfonodos mediastínicos menores de 10 mm. Linfonodo calcificado hiliar derecho. Engrosamiento parietal del esófago distal y de la región cardial, que se asocia a dilatación proximal y a pequeños linfonodos regionales.

Impresión diagnóstica:
Pequeño nódulo pulmonar izquierdo de naturaleza indeterminada, que pudiera corresponder a linfonodo intracisural. Engrosamiento parietal de esófago distal, que se sugiere estudiar en forma dirigida.